Descripción de hallazgos:
Árbol traqueo bronquial principal permeable. Atelectasias subsegmentarias de lóbulo medio y de ambos lóbulos inferiores. No se observan focos de condensación. Leve derrame pleural bilateral. Opacidades en vidrio esmerilado, asociado a escaso engrosamiento septal, de menor cuantía que en examen previo, sugerentes de congestión pulmonar. Cardiomegalia, con severa dilatación de las cuatro cámaras, con mayor compromiso de ambas aurículas. Electrodos epipericárdicos bien posicionados. Válvula mitral protésica. No se observa derrame pericárdico. Dilatación del tronco de la arteria pulmonar, mide 35 mm a nivel de la bifurcación, sin cambios con respecto a estudio previo. Resto de vasos mediastinicos de calibre y trayecto conservados. Placas de ateromas calcificadas en aorta y ramas supra aórticas. Linfonodos mediastinos aumentados en números, menores de 10 mm. Cambios post quirúrgicos en esófago distal con sonda enteral con extremo distal en tercio distal esofágico. Cambios degenerativos de columna dorsal. Alambres de esternotomía indemnes. No se observa lesiones óseas de aspecto agresivo. Persiste el aumento de tamaño hepático. Ya no se observa ascitis. Quiste renal derecho, sin cambios.

Impresión diagnóstica:
Cardiomegalia global, asociada a signos de hipertensión pulmonar. Leve derrame pleural bilateral. Atelectasias parciales de ambos lóbulos inferiores y lóbulo medio. Ateromatosis cálcica aórtica y de ramas supra aórticas.